TC de tórax

Descripción de hallazgos:
Vía aérea principal permeable. Pequeño traqueocele posterolateral derecho. No se observa focos de condensación ni nódulos pulmonares de carácter sospechoso. Ascenso del hemidiafragma derecho. Atelectasias segmentarias en lóbulo medio y lóbulo inferior derecho. Superficie pleural lisa, sin derrame. Grandes vasos mediastínicos permeables y de calibre conservado. Placas de ateroma parcialmente calcificadas en arco aórtico y aorta descendente. Corazón de tamaño normal, no se observa derrame pericárdico. Calcificaciones coronarias. Glándula tiroides aumentada de tamaño, con nódulos hipodensos bilaterales. No se observa adenopatías mediastínicas ni hiliares. Hernia hiatal por deslizamiento, con fondo gástrico ascendido al tórax y contenido líquido en el esófago. Imagen densa mamaria derecha. Reservorio subcutáneo en región pectoral derecha, con extremo de catéter en la unión cavo-atrial. No se observa lesiones óseas de aspecto agresivo.

Impresión diagnóstica:
Sin evidencia de diseminación secundaria. Atelectasias basales derechas y ascenso del hemidiafragma derecho. Hernia hiatal. Ateromatosis aortocoronaria. Bocio nodular.